Informe de TC de tórax
Descripción de hallazgos: Árbol tráqueo bronquial principal permeable. No se observa imágenes de condensación ni nódulos de carácter sospechoso. Superficies pleurales y pericardio sin alteraciones. Corazón de tamaño normal. Grandes vasos mediastínicos de trayecto y calibre normales. Tronco de la arteria pulmonar de 25 mm de diámetro. Placas de ateroma en la pared aórtica y arterias coronarias. No se observa linfonodos mediastínicos de tamaño aumentado. Esqueleto torácico sin lesiones destructivas evidentes.
Impresión diagnóstica: Examen sin evidencias de diseminación secundaria.